Antecedentes: Sepsis observación foco pulmonar. Paciente febril, con mayor soporte ventilatorio. Se dispone de tomografía del 12 de septiembre de 2018 para comparar.
Hallazgos: Cánula traqueal bien situada. Vía aérea central principal permeable. Aumento significativo de las áreas de vidrio esmerilado hacia los lóbulos superiores y zonas medias, así como de los focos de relleno alveolar e imágenes de condensación bilateral, con mayor compromiso del campo pulmonar derecho. Asocia a engrosamiento de los septos, que en regiones donde predomina el vidrio esmerilado, adquieren el aspecto de patrón en empedrado. Persisten algunas bandas atelectásica bilaterales. Mínimo derrame pleural derecho y pericárdico. Aorta torácica y arteria pulmonar de calibre conservado. Vía venosa subclavia derecha con extremo distal en aurícula derecha. Corazón de tamaño normal. No identifico linfonodos mediastínicos mayores de 10 mm. Cambios de aspecto edematoso de la pared toracoabdominal. Sonda enteral avanzada al abdomen. Resto sin cambios.
Impresión diagnóstica: Aumento significativo y extenso compromiso pulmonar por condensaciones, vidrio esmerilado y focos de relleno alveolar bilateral, asociado a engrosamiento septal, de predominio derecho. Dentro de las posibilidades considerar sobreinfección y/o distress respiratorio. Otros diagnósticos alternativos no pueden ser descartados.